Informe de TC de tórax
Antecedentes clínicos: Tumor teste.
Hallazgos: Árbol traqueo-bronquial principal. No se identifican imágenes de condensación. Opacidad nodular subpleural de morfología triangular de 4 mm en lóbulo medio (imagen 167) y otra de 3 mm (imagen 230), con el aspecto de linfonodos intrapulmonares. No se observan nódulos pulmonares sospechosos. Grandes vasos mediastínicos de calibre y trayecto conservados. No se observan linfonodos mediastínicos ni axilares aumentados de tamaño. Corazón de tamaño normal. Placas ateromatosas calcificadas en vasos coronarios. Superficies pleurales y pericardio sin alteraciones. Esqueleto torácico sin lesión de aspecto infiltrativo ni destructivas evidentes.
Impresión: Examen sin evidencia de diseminación torácica. Ateromatosis coronaria.